Tomografía computada de tórax
Hallazgos: Árbol tráqueo bronquial principal permeable. No se observan focos de condensación. Los 3 nódulos visualizados en examen previo en examen previo no presentan cambios: .-Nódulo de 2 mm subpleural en segmento apical superior del lóbulo superior derecho. .-Nódulo de 3 mm en segmento basal medial del lóbulo inferior derecho. .-Nódulo de 3 mm en segmento basal antero medial del lóbulo inferior izquierdo. Persiste adenopatía calcificada en el hilio pulmonar derecho de 15 mm de diámetro menor y algunos linfonodos mediastínicos calcificados, sin cambios. Corazón de tamaño conservado. Grandes vasos mediastínicos permeables, de calibre conservado. Calcificaciones parietales aórticas y corona radiada izquierda. Se observa un puente óseo entre los arcos costales posteriores de la sexta y séptimas costillas derechas.
Impresión: Control de LNH en quimioterapia, persisten 3 pequeños nódulos pulmonares bilaterales de aspecto indeterminado, sin cambios respecto a examen previo.